Tomografía computada de tórax

Hallazgos:
Examen técnicamente adecuado, con buena opacificación de la arteria pulmonar y sus ramas. No se observan defectos de llene en el árbol arterial pulmonar compatibles con trombos. Leve dilatación del tronco de la arteria pulmonar, mide 30 mm de diámetro. Aumento del diámetro de cámaras cardiacas derechas, con relación VD/VI > 1. No se identifica derrame pleural. Leve derame pericárdico. Árbol traqueo-bronquial principal permeable. Atelectasias subsegmentarias bibasales. No se identifican imágenes de condensación ni nódulos en el parénquima pulmonar. Grandes vasos mediastínicos sin alteraciones. No se observan linfonodos mediastínicos aumentados de tamaño Cambios degenerativos de la columna dorsal.

Impresión diagnóstica:
Examen sin evidencias de tromboembolismo pulmonar agudo. Aumento del diámetro de las cámaras cardiacas derechas y del tronco de la arteria pulmonar. Atelectasias subsegmentarias bibasales. Leve derrame pericárdico.